Descripción de hallazgos:
Árbol traqueo-bronquial principal permeable. Pulmones disminuidos de volumen. Compromiso intersticial difuso caracterizado por engrosamiento inter e intralobulillar de distribución periférica y vidrio esmerilado, con leve gradiente ápico -basal, asociado a bronquiolectasias por tracción hacia ambas bases pulmonares. No se observa panal. No se identifica nódulos pulmonares sospechosos. Superficies pleurales y pericardio sin alteraciones. Corazón de tamaño normal. Aorta torácica de calibre normal, con algunas placas de ateroma hipodensas en aorta descendente. Orígenes de troncos supraaórticos permeables. Tronco de la arteria pulmonar permeable, mide 23 mm. No se observa trombos en sus ramas principales. No se observa linfonodos mediastínicos aumentados de tamaño. Esqueleto torácico sin lesiones traumáticas ni infiltrativas evidentes. Nódulo tiroideo izquierdo de 15 mm.

Impresión:
Signos de enfermedad intersticial difusa, con algunos elementos de fibrosis, que impresiona en contexto de enfermedad de base. Nódulo tiroideo izquierdo. Ateromatosis aórtica.